INFORME DE TC DE TÓRAX

DESCRIPCIÓN DE HALLAZGOS:
Árbol traqueo-bronquial principal permeable. Escasas secreciones traqueales. No se observa imágenes de condensaciones. Imagen nodular de contornos irregulares de 8 mm apical derecha (imagen 60, serie 1), que determina retracción del parénquima adyacente. Nódulo sólido de 3 mm en segmento posterior del LSD (imagen 101). Otra imagen nodular de 4 mm en el mismo segmento (imagen 122). Atelectasia sub-segmentaria lingular inferior izquierda. Superficies pleurales y pericardio sin alteraciones. Corazón de tamaño normal. Grandes vasos mediastínicos de calibre normal. Aorta elongada. No se observa linfonodos mediastínicos aumentados de tamaño. Esqueleto torácico sin lesiones.

IMPRESIÓN:
Opacidad nodular pulmonar apical derecha de naturaleza indeterminada, se sugiere controlar.